INFORME DE TC DE TÓRAX

HALLAZGOS:
Retículo intralobulillar de predominio basal y posterior, mayor a derecha, asociado a bronquiectasias por tracción, mayor en las bases, que ha permanecido estable en cuanto su extensión. Ha disminuido notoriamente el vidrio esmerilado asociado. No se observa panalización. Árbol tráqueo-bronquial principal permeable. Tráquea desviada a izquierda. No se observa imágenes de condensación ni nódulos sospechosos. Corazón de tamaño normal, desplazado hacia la izquierda secundario a ascenso del hemidiafragma derecho. Calcificaciones en aorta y vasos supraaórticos. Pericardio sin alteraciones. Reservorio en pared torácica izquierda con extremo en aurícula derecha. Grandes vasos mediastínicos de calibre normal. No se observa linfonodos mediastínicos aumentados de tamaño. Esqueleto óseo sin lesiones.

IMPRESIÓN DIAGNÓSTICA:
Signos de enfermedad pulmonar intersticial difusa, con regresión del vidrio esmerilado visto en examen previo y estabilidad de los elementos de fibrosis. Ateromatosis aórtica.